TOMOGRAFÍA COMPUTADA DE TÓRAX
HALLAZGOS: Examen técnicamente adecuado, con buena opacificación de la arteria pulmonar y sus ramas. Persisten los defectos de llene de la arteria pulmonar izquierda, los que se extienden hacia ramas segmentarias para língula y lóbulo inferior, sin cambios significativos. Además en este estudio son visibles defectos de llene de similares características, que comprometen algunas ramas segmentarias del lóbulo superior izquierdo y un pequeño defecto en una rama subsegmentaria basal posterior del lóbulo inferior derecho. Tronco de la arteria pulmonar de calibre normal, mide 23 mm de diámetro. Cámaras cardíacas de tamaño conservado, con adecuada relación VD/VI menor a 1 y sin signos de sobrecarga derecha. Aorta torácica de calibre normal, con calcificaciones parietales en arco. No observo linfonodos mediastínicos aumentados de tamaño. Derrame pleural bilateral, leve a derecha y laminar a izquierda. Pericardio sin alteraciones. Árbol traqueobronquial principal permeable. Pulmones hipoinsuflados, sin imágenes de condensación ni nódulos. Atelectasias en segmentos basales del lóbulo inferior derecho. Discreto engrosamiento liso de septos, lo que puede traducir congestión. Esqueleto torácico sin lesiones de aspecto agresivo. Secuelas de fracturas de arcos costales anteriores izquierdos. Cambios degenerativos de la columna dorsal.
IMPRESIÓN: Tromboembolismo pulmonar de aspecto reciente central izquierdo y segmentario bilateral, sin signos de sobrecarga ventricular derecha. Leve derrame pleural bilateral.